Informe de TC de tórax
Hallazgos: Traquea y Bronquios principales de calibre conservado y permeables Gran conglomerado de adenopatías mediastinicas que se extiende desde el espacio supraesternal, comprometiendo todos los compartimentos mediastínicos, desplazando y envolviendo las estructuras vasculares, sin comprimirlas. Arco áortico y vasos supraaórticos de calibre conservado y permeable Arteria pulmonar de calibre conservado y permeable hasta sus ramas segmentarias. Tronco de arteria pulmonar con sus ramas lobares y segmentarias de amplitud conservada y permeables, sin imágenes endoluminales sugerentes de trombo. Cavidades cardiacas de tamaño normal. Derrame pleural bibasal, moderado a derecha y severo a izquierda con atelectasia del lóbulo inferior izquierdo. Conglomerado de adenopatías axilares, cervicales bilaterales, supradiafragmáticas, cadena mamaria interna y retrocrurales.
Impresión diagnóstica: Examen negativo para TEP. Hallazgos compatibles con sindrome linfoproliferativo. Moderado derrame pleural derecho y severo a izquierda con atelectasia del lóbulo inferior izquierdo.